TOMOGRAFÍA COMPUTADA DE TÓRAX

HALLAZGOS:
Se cuenta con examen previo del 03/11/2011 para comparar. La masa hiliar derecha ha aumentado de tamaño, mide 6,5 x 6,1 en sus diámetros máximos en el eje transversal y anteroposterior respectivamente (media 5,5 x 5,8 en esos niveles en examen previo). El lumen del bronquio del segmento anterior del lobulo superior derecho se observa ocupado, posiblemente por compromiso tumoral. Ha aumentado la extensión hacia la arteria interlobar derecha y la aurícula izquierda. Tambien se observa compromiso de la vena pulmonar superior derecha. Compromiso pulmonar intersticial difuso con elementos de fibrosis sin cambios significativos. Adenopatía mediastínica prevascular de 23 mm, de similares características que en examen previo. No se observa derrame pleural. Cámaras cardiacas de tamaño normal.

IMPRESIÓN DIAGNÓSTICA:
Aumento de tamaño de la masa hiliar derecha con invasión de arteria interlobar vena pulmonar superior y aurícula izquierda .